TC DE TÓRAX

ANTECEDENTES:
Obs obstrucción intestinal. Tumor retroperitoneal operado.

HALLAZGOS:
Tráquea y bronquios permeables. No se observan focos de condensación. Bandas atelectásicas subsegmentarias bilaterales. No se observan nódulos pulmonares sospechosos. Superficies pleurales normales, sin derrame. Aorta torácica y arteria pulmonar de calibre conservado. Placas de ateroma en la pared aórtica y arterias coronarias. Corazón de tamaño normal. No se observan adenopatías hiliares o mediastínicas. Pequeños nódulos tiroideos. Linfonodos cervicales inferiores y axilares normales. Estructura ósea sin lesiones destructivas o infiltrativas.

IMPRESIÓN:
Examen sin hallazgos sugerentes de diseminación en el tórax.